TOMOGRAFÍA COMPUTADA DE TÓRAX

DESCRIPCIÓN DE HALLAZGOS:
Árbol traqueo-bronquial principal permeable. No han aparecido focos de condensación. No se observa el nódulo subsólido descrito en estudio previo ni otros nódulos. Superficies pleurales y pericárdica sin alteraciones. Corazón de tamaño conservado. Grandes vasos mediastínicos de trayecto y calibre normal. No han aparecido linfonodos mayores a 10 mm. Esqueleto torácico sin lesiones de aspecto agresivo. Escaso tejido tímico en mediastino anterior, con aspecto de hiperplasia. Reservorio de quimioterapia en región pectoral derecha, con extremo distal en aurícula derecha. Nódulos tiroideos bilaterales de similares características.

IMPRESIÓN:
Examen sin evidencia de diseminación de primario conocido. Resto del estudio sin cambios significativos.